Tomografía computada de tórax
Hallazgos: Examen técnicamente adecuado, con buena opacificación de la arteria pulmonar y sus ramas. Defectos de llene centrales, de aspecto agudo en las arteria lobares para el lóbulo superior, medio e inferior a derecha con extensión a todos los segmentos exceptuando sólo el apical. A izquierda también observan defectos de llene en una arteria subsegmentaria del segmento apicoposterior del lóbulo superior, y de las arterias lingulares y para el segmento anteromedial del lóbulo inferior. Tronco de la arteria pulmonar de 25 mm de diámetro. Cámaras cardiacas derechas aumentadas de tamaño, con rectificación del septo interventricular y relación VD/VI mayor a 1. Resto de grandes vasos mediastínicos sin alteraciones. No se observan linfonodos mediastínicos aumentados de tamaño. Árbol traqueo-bronquial principal permeable. Derrame pleural moderado bilateral asociado a atelectasia pasiva de los segmentos basales adyacentes. Esqueleto torácico sin lesiones traumáticas ni infiltrativas evidentes.
Impresión diagnóstica: Tromboembolismo pulmonar bilateral multisegmentario con signos de sobrecarga ventricular derecha. Moderado derrame pleural bilateral con atelectasias pasivas de los segmentos pulmonares adyacentes.